Informe de TC de tórax

Hallazgos:
Artefacto por movimiento respiratorio. Vía aérea principal permeable. Engrosamiento septal liso y del intersticio peribroncovascular asociado a vidrio esmerilado en el LSD. Atelectasias de gran parte de los lóbulos inferiores y del segmento apical del LSD. Foco de condensación periférico en los segmentos posterior y apical del lóbulo superior derecho. No se observa nódulos sospechosos. Moderado a severo derrame pleural bilateral, a derecha con algunas burbujas de gas en su espesor y signos de loculación. Además presenta engrosamiento y realce pleural, más acentuado hacia la región apical. Elementos hiperdensos en la pleura parietal derecha secundarios a pleurodesis. El derrame izquierdo no muestra signos de loculación. Cambios inflamatorios caracterizados por aumento de la atenuación y del volumen del tejido adiposo extrapleural derecho. Corazón de tamaño normal. Grandes vasos mediastínicos de calibre y trayecto normales. El tronco de la arteria pulmonar mide 25 mm de diámetro. Ateromatosis cálcica de la aorta y arterias coronarias. Vía venosa subclavia derecha con extremo distal en la vena cava superior. Adenopatías subcarinal, hiliares y paratraqueal baja derechas. No se observa lesiones óseas traumáticas ni destructivas. Enfisema de partes blandas en la región pectoral derecha. Aumento de la densidad del tejido graso subcutáneo de la pared torácica, compatible con edema.

Impresión diagnóstica:
Empiema loculado derecho moderado a severo. Moderado derrame pleural a izquierda. Signos de edema pulmonar bilateral. Vidrio esmerilado en lóbulo superior izquierdo, posiblemente por edema. Foco de relleno alveolar en el lóbulo superior derecho. Adenopatías mediastínicas. Ateromatosis aortica y coronaria.